HALLAZGOS: Tráquea y bronquios permeables y de calibre normal. Parénquima pulmonar de estructura conservada, sin nódulos. Superficies pleurales normales. Corazón de tamaño normal. Pericardio sin alteración. Linfonodos mediastínicos normales.
IMPRESIÓN: Examen sin hallazgos patológicos.